Hallazgos:
Árbol tráqueo-bronquial principal permeable. Grandes vasos mediastínicos de trayecto y calibre normal. Pulmones bien insuflados. Todos los nódulos descritos en examen previo son visibles, y no han variado en tamaño ni en densidad. No han aparecido nuevos nódulos. No se observa derrame pleural. No se observan linfonodos mediastínicos aumentados de tamaño. Corazón de tamaño normal.

Impresión:
Pequeños nódulos pulmonares de naturaleza indeterminada, sin cambios significativos respecto a examen previo.